Hallazgos: Tráquea y bronquios principales permeables. No se observa imágenes de condensación. tenues opacidades nodulares en vidrio esmerilado en el segmento posterior del lóbulo superior derecho de hasta 5 mm. Bandas atelectásicas subsegmentarias en lóbulo inferior izquierdo y língula. Superficies pleurales y pericardio sin alteraciones. Corazón de tamaño normal. Grandes vasos mediastínicos de calibre y trayecto conservados. No se identifican linfonodos mediastinicos aumentados de tamaño. Linfonodos calcificados parcialmente subcarinales y paratraqueales. Múltiples lesiones óseas escleróticas de aspecto secundario que han aumentado en número y tamaño respecto a estudio previo, comprometiendo los cuerpos vertebrales, esternales y costales bilaterales, identificando posibles fracturas en hueso patológico en los arcos posteriores 7º, 10º derechos y 9° izquierdo. Tiroides aumentada de tamaño.
Impresión diagnóstica: Pequeños nódulos en vidrio esmerilado en lóbulo superior derecho, que pudieran ser de origen inflamatorio infeccioso. Sin embargo dado antecedentes se sugiere controlar.